Hallazgos: Árbol traqueo-bronquial principal permeable. Secreciones traqueales. No se observa imágenes de condensación. Atelectasia subsegmentaria basal derecha. Pequeños nódulos calcificados en el lóbulo medio, benigno. Enfisema paraseptal focal en LSI. Superficies pleurales y pericardio sin alteraciones. Corazón de tamaño normal. Grandes vasos mediastínicos de trayecto y calibre normales. Ateromatosis calcificada aortica, supraaortica y coronaria. No se observa linfonodos mediastínicos aumentados de tamaño. Esqueleto torácico sin lesiones. Nódulos tiroideos hipodensos bilaterales. Leve espondilosis dorsal. Pequeño nódulo de estirpe lipomatosa en los músculos de la región escapular derecha, posiblemente lipoma.
Impresión diagnóstica: Atelectasia basal derecha. Ateromatosis aortica, de vasos supraaorticos y coronaria. Pequeños nódulos tiroideos bilaterales.